Tomografía computada de tórax
Descripción de hallazgos: La raíz de la aorta mide 40 mm, la aorta ascendente 28 mm. y la aorta descendente mide 24 mm. No se observan placas de ateroma. Troncos supraaórticos de calibre normales. El nacimiento de las arterias coronarias es normal. Corazón de tamaño normal. Válvula aórtica bicúspide. Tronco de la arteria pulmonar de 27 mm de diámetro. Árbol traqueo-bronquial principal permeable. Pulmones adecuadamente insuflados, sin imágenes de condensación ni nódulos mayores a 4 mm. Grandes vasos mediastínicos de trayecto conservado No se observan linfonodos mediastínicos aumentados de tamaño. Superficies pleurales y pericardio sin alteraciones. Esqueleto torácico sin lesiones.
Impresión: Válvula aórtica bicúspide. Leve dilatación de la raíz aórtica.